Informe de TC de tórax
Hallazgos: Examen técnicamente limitado por artefacto de movimiento. Árbol traqueo-bronquial principal permeable. Pulmones regularmente insuflados, sin imágenes de condensación ni nódulos. Densidades en vidrio esmerilado subpleurales bilaterales posiblemente en contexto de hipoonsuflación. Quiste con contenido aéreo de 17 mm en el lóbulo inferior derecho. Superficies pleurales y pericardio sin alteraciones. Corazón de tamaño aumentado. Arteria pulmonar de calibre aumentado, con diámetro de 34 mm. Aorta de calibre conservado, con placas ateromatosas calcificadas en su pared. No se observan linfonodos mediastínicos aumentados de tamaño. Espondilosis dorsal.
Impresión diagnóstica: Signos de hipertensión pulmonar. Ateromatosis cálcica de la aorta. Aumento del tamaño cardiaco.